HALLAZGOS: Aorta ascendente dilatada, mide 5.8 cm, con un flap de disección que se origina desde aorta ascendente, comprometiendo aorta torácica descendente y abdominal hasta el origen de arterias iliacas externa derecha e iliaca interna izquierda. El flap se extiende a cefálico a arteria subclavia izquierda. Dilatación aneurismática de aorta abdominal, con diámetro de hasta 2.9 cm. Del lumen verdadero se origina el tronco celiaco, mesenterica superior, arteria renal derecha y mesenterica inferior. El origen de la arteria renal izquierda es mixto. Pequeño flap contenido en tercio medio de arteria mesenterica superior. Dilatación aneurismática en ramificación en hilio de arteria renal derecha. Algunas placas ateromatosas calcificadas multisegmentarias en aorta abdominal, que no producen una estenosis significativa. Cardiomegalia. No se observa derrame pericardico, en especial no hay hemopericardio. No hay evidencias de compromiso visceral secundario ni signos de compromiso isquémico de órganos abdominales.
IMPRESIÓN: Disección aortica Stanford A, que se origina desde aorta ascendente, comprometiendo aorta torácica descendente y abdominal hasta el origen de arterias iliacas externa derecha e iliaca interna izquierda. El flap se extiende a cefálico a arteria subclavia izquierda.